Tomografía computada de tórax

Hallazgos:
Árbol traqueo-bronquial principal permeable. No se observa focos de condensación ni nódulos sospechosos. No se observa derrame pleural. Corazón de tamaño normal. Pericardio sin alteraciones. Grandes vasos mediastínicos de trayecto y calibre conservados. No se observan adenopatías mediastínicas. Esqueleto torácico sin lesiones destructivas. Catéter venoso central periférico izquierdo con extremo distal en aurícula derecha.

Impresión:
Examen sin hallazgos patológicos.